Tomografía computada de tórax
Hallazgos: Se logra adecuado contraste a nivel de arteria pulmonar y ramas segmentarias. Persiste defecto de llenado en tronco anterior e interlobar derecha con extensión a ramas segmentarias basales del lóbulo inferior derecho y pequeño defecto filiforme en arteria interlobar izquierda. Arteria pulmonar a nivel de la bifurcación de calibre normal, mide 28mm. Cámaras cardiacas de tamaño normal, sin desviación de septo y con relación VD/VI mayor a 1. Discreto engrosamiento pericárdico. Árbol tráqueo-bronquial principal permeable. Grandes vasos mediastínicos de trayecto y calibre normal. Pulmones bien insuflados, sin imágenes de condensación ni nódulos. No se observa derrame pleural. No se observa linfonodos mediastínicos aumentados de tamaño.
Impresión diagnóstica: Signos de TEP sin cambios significativos respecto a carga embolígena. Relación VD/VI mayor a 1, lo que puede indicar sobrecarga ventricular derecha. Discreto engrosamiento pericárdico.